Hallazgos:
Árbol traqueo-bronquial principal permeable. Engrosamiento paredes bronquiales. No se observa imágenes de condensación. Ya no se identifican los focos peribroncovasculares del lóbulo inferior izquierdo y la língula. Tenues densidades centrolobulillares en vidrio esmerilado en el lóbulo medio. Persiste el patrón de atenuación en mosaico, con áreas de menor atenuación y disminución de las estructuras vasculares en el lóbulo inferior izquierdo y língula. No se observa nódulos mayores de 5 mm. Pequeños nódulos pulmonares de 3 mm en segmento medial del lóbulo medio (imagen 222), sin cambios y de 2 mm en segmento posterior de lóbulo superior derecho (imagen 135), que pueden corresponder a impactaciones mucosas. Superficies pleurales y pericardio sin alteraciones. Corazón de tamaño normal. Grandes vasos mediastínicos de trayecto y calibre normales. No se observa adenopatías mediastínicas. Lesión ósea insuflativa de bordes escleróticos en el noveno arco posterior costal derecho de aspecto no agresivo, sin cambios. Reservorio de quimioterapia en región pectoral derecha con extremo distal en vena cava superior. Esófago - entero anastomosis, sin cambios. Nódulo tiroideo derecho hipodenso de 12 mm, sin variaciones significativas.

Impresión diagnóstica:
Sin evidencias de diseminación secundaria. Signos de de bronquiolitis constrictiva izquierda. Tenues densidades nodulares centrolobulillares en el lóbulo medio, de aspecto inflamatorio. Resto del estudio sin variaciones significativas.